Tomografía computada de tórax

Descripción de hallazgos:
Árbol tráqueo-bronquial principal permeable. Grandes vasos mediastínicos de trayecto normal normal. . Discreta dilatación de la aorta descendente. Ateromatosis aórtica y coronaria. Pulmones bien insuflados, sin imágenes de condensación. Engrosamiento de septos interlobulillares basales bilaterales y áreas de atenuación en vidrio esmerilado. Derrame pleural bilatera laminar. Fibrosis periosteofito en segmento basal posterior de LID. Corazón de tamaño normal. Masa de 4 cm de diámetro con densidad de partes blandas en situación paracardíaca izquierda e inmediatamente anterior al bronquio basal común del lóbulo inferior e impresionando discretamente la pared de la aurícula izquierda. Numerosos nódulos calcificados bilaterales menores de 4 mm de carácter benigno. Nódulo sólido paracisural, de carácter indeterminado, de 14 mm de diámetro en segmento lateral del lóbulo medio (imagen 241). Nódulo sólido subpleural, de carácter indeterminado, de 11 mm de diámetro en segmento lateral del lóbulo medio (imagen 207). Nódulo sólido subpleural, de carácter indeterminado, de 9 mm de diámetro en segmento anteromedial del lóbulo inferior izquierdo (imagen 224). Linfonodos paratraqueales, el mayor de las cuales mide 12 mm (paratraqueal inferior derecho). Osteofitos en cuerpos vertebrales de vértebras torácicas.

Impresión:
Engrosamiento del intersticio periférico y derrame pleural bilateral, posiblemente secundario a falla cardiaca. Nódulos pulmonares bilaterales de carácter indeterminado en los segmentos mencionados. Masa paracardíaca izquierda, la que se sugiere estudiar en forma dirigida con medio de contraste.. Ateromatosis aórtica y coronaria.